Descripción de hallazgos:
Adecuado contraste de arteria pulmonar y ramas principales. Dilatación y defecto de lleno en rama subsegmentaria anterior del LSI compatible con trombo. Tronco arterial pulmonar de calibre normal. Corazón de tamaño no conservado, con una relación VD - VI menor de 1. Aorta torácica de calibre normal. Linfonodos mediastínicos menores de 10 mm. Algunos linfonodos retrocrurales de hasta 6 mm. Vía aérea principal permeable. Tubo endotraqueal extremo distal a 51 mm de la carina. Leve engrosamiento bilateral de las paredes bronquiales. Focos de condensación y atelectasia de los lóbulos inferiores, algo mayor derecha. Derrame pleural bilateral moderado. No se observan nódulos pulmonares sospechosos. Esqueleto torácico sin lesiones destructivas. Vía venosa central derecha con extremo distal en vena cava superior.

Impresión diagnóstica:
Tromboembolismo pulmonar subsegmentario izquierdo, sin signos de sobrecarga ventricular derecha. Moderado derrame pleural bilateral. Atelectasia y condensación bibasales.